TC de tórax
Hallazgos: Árbol tráqueo-bronquial principal permeable. Grandes vasos mediastínicos de trayecto y calibre normal. La aorta ascendente mide 32 mm y la descendente 23 mm. El tronco de la arteria pulmonar principal mide 29 mm Granuloma calcificado en el LII Se observan nódulos ubicados en los siguientes segmentos: SEGMENTO Medida (mm) Anterior LSD 6 Medial del lóbulo medio 7 Posterior LII 15 Anteromedial LII 5 Anteromedial LII 3 Anterior LSI 3 No se observa derrame pleural. No se observa linfonodos mediastínicos aumentados de tamaño. Corazón de tamaño normal.
Impresión: Nódulos pulmonares bilaterales sospechosos de implantes secundarios